Informe de TC de tórax
Hallazgos: Árbol traqueo-bronquial principal permeable. Pulmones sin imágenes de condensación ni nódulos. Superficies pleurales y pericardio sin alteraciones. Corazón de tamaño normal. Grandes vasos mediastínicos de trayecto y calibre normales. En particular, no se observa trombos en los segmentos valorables de las venas yugulares internas. No se observa linfonodos mediastínicos aumentados de tamaño. Esqueleto torácico sin lesiones traumáticas ni destructivas, con discretos cambios degenerativos. Pequeñas lesiones hepáticas hipodensas, de aspecto quístico. Aumento de densidad del tejido adiposo de la raíz del mesenterio, con presencia algunas pequeñas adenopatías.
Impresión: Signos de paniculitis mesentérica.